TC de tórax
Hallazgos: Tráquea y bronquios principales permeables y de calibre conservado. No se observan focos de condensación ni nódulos pulmonares. Superficies pleurales normales, sin derrame. Grandes vasos de configuración y calibre conservado. Ateromatosis aórtica. Corazón de tamaño normal. No se observa linfonodos hiliares o mediastínicos aumentados de tamaño. Hernia hiatal por deslizamiento. Glándulas suprarrenales normales. Esteatosis hepática. No se observan adenopatías ni masas axilares en este control. Planos musculares de aspecto tomográfico normal. Espondilosis dorsal.
Impresión diagnóstica: Ateromatosis aórtica. Hernia hiatal por deslizamiento. Esteatosis hepática. No se observaron masas ni adenopatías axilares en este estudio.